Tomografía computada de tórax

Descripción de hallazgos:
Árbol traqueo-bronquial principal permeable. Tubo endotraqueal con extremo distal a 35 mm de la carina. Extensos focos de condensación bilaterales de distribución parcheada, peribroncovascular y periférica, con áreas de respeto subpleural Leve derrame pleural derecho y laminar a izquierda. Corazón aumentado de tamaño. No se observa derrame pericárdico. Aumento de calibre del tronco de la arteria pulmonar, mide 33 mm. Resto de grandes vasos mediastínicos de trayecto y calibre normales. Adenoaptías mediastínicas paratraqueales, subcarinales y subaórticas de hasta 11mm. Esqueleto torácico sin lesiones traumáticas ni infiltrativas evidentes. Vía venosa central yugular derecha, con extremo distal en vena cava superior. Sonda enteral con extremo distal en estómago.

Impresión:
Condensaciones pulmonares bilaterales, compatibles con neumonía multifocal. Leve derrame pleural bilateral. Adenopatías mediastínicas, probablemente reactivas. Dilatación del tronco de la arteria pulmonar.